Informe de TC de tórax
Antecedentes: Observación cáncer gástrico. Unión gastroesofágica. Estudio de diseminación.
Descripción de hallazgos: Árbol traqueobronquial principal permeable. Pequeño traqueocele posterolateral derecho, no complicado. Secreciones traqueales y en bronquio para el segmento basal posterior del lóbulo inferior derecho. No se identifican focos de condensación ni nódulos sospechosos. Densidades reticulares subpleurales bilaterales con cierto predominio hacia las bases donde se asocian tenues opacidades en vidrio esmerilado. Estos cambios persisten en adquisiciones en prono. No se observa panalización. Grandes vasos mediastínicos de calibre y trayecto normales. Superficies pleurales y pericardio sin alteraciones. Corazón de tamaño normal. Calcificaciones en descendente anterior. Linfonodos mediastínicos, hiliares y/o axilares menores de 10 mm. Esqueleto torácico sin lesiones agresivas evidentes. Engrosamiento parietal de la unión gastroesofágica del fondo gástrico y parte del cuerpo. Esófago torácico proximal al engrosamiento parietal se observa moderadamente dilatado, con contenido líquido aéreo.
Impresión diagnóstica: Estudio sin evidencia de diseminación torácica de primario en estudio. Signos de enfermedad pulmonar intersticial incipiente, sin elementos de fibrosis ni caracteres de especificidad y de extensión limitada. Ateromatosis coronaria. Engrosamiento parietal del estómago y unión gastroesofágica, de aspecto neoplásico.